Informe de TC de tórax

Antecedentes:
Cáncer de colon derecho.

Hallazgos:
Vía aérea superior al que principales permeables. Calibre conservado. Corazón de configuración normal. No se observa derrame pericárdico. No se identifican adenopatías hiliares ni mediastínicas, tampoco axilares ni supraclaviculares. Tiroides de morfología normal con imágenes nodulares hipodensas en el lóbulo izquierdo de 4 mm. Ateromatosis cálcica de la aorta y de ramas arteriales supra aórticas. Nódulo sólido no cálcico de 2 mm en el lóbulo medio, imagen 193. Granulomas calcificados en ambos pulmones. No se observa derrame pleural ni neumotórax. Compromiso degenerativo de la columna dorsal.

Impresión diagnóstica:
Aislado nodulillo pulmonar en lóbulo medio, de naturaleza indeterminada. Nódulo tiroideo izquierdo. Estudiar con ecografía. Ateromatosis cálcica de la aorta.